HALLAZGOS:
Traquea y bronquios permeables, de calibre normal. No se observan focos de condensación. Cuatro nódulos pulmonares de diferentes tamaños, de contornos lobulados, el mayor de ellos de 16 mm en el lóbulo superior izquierdo (imagen 141). Superficies pleurales normales, sin derrame. Aorta torácica y arteria pulmonar de calibre conservado. Corazón de tamaño normal. Linfonodos hiliares y mediastínicos de tamaño normal. No se identifican lesiones óseas.

IMPRESIÓN:
Nódulos pulmonares bilaterales compatibles con metástasis.